Informe de TC de tórax
Descripción de hallazgos: Examen técnicamente adecuado, con buena opacificación de la arteria pulmonar y sus ramas. Defecto de llene central en la arteria para el lóbulo superior derecho Tronco de la arteria pulmonar de 27 mm de diámetro, normal. Dilatación de la arteria pulmonar derecha de hasta 29 mm. Cámaras cardiacas de tamaño conservado, con relación VD/VI < 1. Grandes vasos mediastínicos sin alteraciones. Tronco arterial braquiocefálico y sus ramas elongadas, con aparente estenosis en el origen de la carótida común derecha. No se observa adenopatías mediastínicas. Superficies pleurales y pericardio sin alteraciones. Árbol traqueo-bronquial principal permeable. Atelectasias subsegmentarias bibasales. Imágenes de retículo intralobulillar subpleural y bronquiectasias por tracción de predominio basal izquierdo, sin panalización. No se observa imágenes de condensación ni nódulos sospechosos. Fracturas costales derechas antiguas. Glándula tiroides aumentada de tamaño. Hernia hiatal.
Impresión diagnóstica: Tromboembolismo pulmonar agudo, en la rama para el LSD, sin signos de sobrecarga ventricular. Enfermedad pulmonar difusa, con elementos de fibrosis. Bocio difuso.